INFORME DE TC DE TÓRAX
HALLAZGOS: Traquea y bronquios sin lesiones endoluminales. En el lóbulo superior izquierdo se observan opacidades lineales y disminución de volumen de aspecto cicatricial. Enfisema paraseptal asociado a esta disminución de volumen. Signos de enfermedad pulmonar intersticial caracterizado por la presencia de opacidades irregulares, bronquiectasias y broncolectasias por tracción en ambos pulmones. En el lóbulo inferior izquierdo se observan cambios quísticos destacados especialmente en la región inferior que impresionan ser secundarias a secuela de la tuberculosis. A este nivel algunas de estas cavidades se encuentran ocupadas por contenido líquido, formando un nivel hidroaéreo, compatible con compromiso infeccioso. En ambos pulmones además se aprecia aumento de densidad difuso en vidrio esmerilado con algunas áreas de respeto que dan el aspecto en mosaico. Imágenes de panalización en ambos pulmones, especialmente definidas en el lóbulo inferior derecho. Nódulos pulmonares bilaterales, de contornos bien definidos, más numerosos en el pulmón izquierdo, no mayores de 6 mm. No se observa derrame pleural. Corazón aumentado de tamaño a expensas principalmente de las cavidades izquierdas. Ateromatosis aórtica y de arterias coronarias. No se observan linfonodos hiliares o mediastínicos aumentados de tamaño. Clips quirúrgicos de revascularización miocárdica. Glándulas suprarrenales normales. Calcificaciones pleurales en la superficie diafragmática izquierda.
IMPRESIÓN DIAGNÓSTICA: Hallazgos compatibles con secuelas de tuberculosis y cambios quísticos especialmente en el lóbulo inferior izquierdo con niveles hidroaéreos compatibles con un proceso infeccioso agregado. Enfermedad pulmonar intersticial difusa con signos de fibrosis, sin hallazgos típicos de UIP, dado por la extensa área de aumento de densidad en vidrio esmerilado visible. Nódulos pulmonares bilaterales probablemente correspondan a granulomas. Corazón aumentado de tamaño. Ateromatosis aórtica y de arterias coronarias.